Tomografía computada de tórax

Hallazgos:
Árbol traqueo-bronquial principal permeable. Pulmones adecuadamente insuflados, sin imágenes de condensación. Pequeños nódulos pulmonares bilaterales, menores de 4mm, algunos de ellos subpleurales, sin cambios con respecto a estudio previo. Superficies pleurales y pericardio sin alteraciones. Corazón de tamaño normal. Grandes vasos mediastínicos de trayecto y calibre normales. Calcificaciones parietales en aorta y algunas ramas coronarias. No se observan linfonodos mediastínicos aumentados de tamaño. Esqueleto torácico sin lesiones.

Impresión:
Nódulos pulmonares de naturaleza indeterminada, sin cambios con respecto a estudio previo. Ateromatosis aorto-coronaria.